Informe de TC de tórax

Descripción de hallazgos:
Vía aérea principal permeable, engrosamiento de las paredes bronquiales difuso. No se observa focos de condensación ni nódulos de carácter sospechoso. Atelectasia parcial del lóbulo medio, con bronquio lobar permeable. Enfisema pulmonar paraseptal y centrolobulillar leve. No se identifica derrame pleural. Grandes vasos mediastínicos de calibre conservado, con calcificaciones parietales aórticas y en el origen de los troncos supraaórticos. Corazón de tamaño normal. Calcificaciones coronarias. No se observa derrame pericárdico. No se identificaron adenopatías. Imagen focal hepática en el segmento VI de 21 mm, inespecífica. Ginecomastia bilateral. Sin lesiones óseas de carácter agresivo. Ascenso de la cúpula frénica izquierda.

Impresión:
Atelectasia parcial del lóbulo medio. Enfisema pulmonar. Ateromatosis aortocoronaria.